Tomografía computada de tórax

Descripción de hallazgos:
Tráquea y bronquio principal izquierdo permeable. Bronquio principal derecho de calibre disminuido, sin cambios. Oclusión de bronquios segmentarios apical y anterior del lóbulo superior derecho y disminución de calibre de bronquio para segmento posterior ipsilateral por compresión extrínseca, asociado a atelectasia. Aumento del tamaño de la masa sólida del lóbulo superior derecho, que en su eje axial tiene un diámetro máximo de 67 mm (previo de 57 mm), esta presenta realce heterogéneo, con áreas hipodensas centrales y calcificaciones. La masa determina compresión de la vena cava superior, el drenaje venoso llega al corazón a través de la vena cava inferior mediante el sistema ácigos, con extenso desarrollo de circulación colateral venosa mediastínica y torácica. Oclusión del tronco venoso braquiocefálico derecho. Aumento del número y tamaño de los nódulos sólidos pulmonares bilaterales. En particular, el nódulo del lóbulo superior izquierdo actualmente mide 6 mm (imagen 122), previamente medía 3 mm, adyacente a este, se identifica otro nódulo de 3 mm (imagen 112), no visible en el estudio anterior. El nódulo del segmento superior del lóbulo inferior derecho, también de mayor tamaño, actualmente mide 5 mm (imagen 119) (previo 3 mm). En el lóbulo medio se identifica al menos 3 nódulos de sólidos de hasta 3 mm, de reciente aparición. Enfisema paraseptal y centrolobulillar, sin cambios. No se identifica derrame pleural. Leve derrame pericárdico. Corazón de tamaño normal. Calcificaciones en arterias coronarias. Placas de ateroma parcialmente calcificadas en aorta torácica y segmento visible de la aorta abdominal, con algunas ulceradas, sin cambios significativos. Ateromatosis calcificada de vasos supraaórticos. La adenopatía subcarinal mide actualmente 10 mm, previamente 13 mm. Adenopatía hiliar derecha de 14 mm, de mayor tamaño. Adenopatías cervicales inferiores bilaterales, de hasta 12 mm, de mayor tamaño y número que en estudio previo. Se ha retirado el reservorio de quimioterapia. Esqueleto torácico sin lesiones infiltrativas. Secuelas de fracturas costales bilaterales. Han aparecido nódulos sólidos en las glándulas suprarrenales, el mayor a izquierda de 20 mm.

Impresión:
Masa pulmonar del lóbulo superior derecho de mayor tamaño que en estudio previo, con compresión de la vena cava superior, según lo descrito. Aumento del número y tamaño de los nódulos pulmonares bilaterales y de las adenopatías cervicales bilaterales e hiliar derecha. Enfisema pulmonar. Ateromatosis aórtica, coronaria y de vasos supraaórticos. Nódulos sólidos suprarrenales sugerentes de implantes secundarios.